TOMOGRAFÍA COMPUTADA DE TÓRAX

HALLAZGOS:
Artefacto de movimiento. Vía aérea principal permeable. Condensación y atelectasia de gran parte de los lóbulos inferiores. Algunos nódulos pulmonares derechos, el mayor de 5 mm en el segmento basal anterior del lóbulo inferior derecho. Moderado derrame pleural bilateral, a izquierda con componente cisural. No se observa neumotórax. Aorta de calibre conservado, con placa de ateroma parietales calcificadas. El tronco de la arteria pulmonar mide aproximadamente 38 mm. Corazón de tamaño conservado. Moderado derrame pericárdico. Calcificaciones en plano valvular mitral y aortico. Linfonodos cervicales inferiores, paratraqueales superiores e inferiores bilaterales y retrocrurales aumentados de tamaño, constituyendo un conglomerado en la región paratraqueal superior derecha de aproximadamente 26 x 14 mm y en la región retrocrural izquierda adenopatia de 24 mm. Sonda enteral con extremo infradiafragmático. Tornillo de fijación en cabeza humeral derecha.

IMPRESIÓN:
Condensación y atelectasia de los lóbulos inferiores. Adenopatías cervicales inferiores y mediastínicas. Derrame pleural bilateral y moderado derrame pericárdico. Pequeños nódulos pulmonares derechos de naturaleza indeterminada. Aumento de calibre del tronco de la arteria pulmonar, que puede traducir hipertensión pulmonar. Ateromatosis cálcica aórtica.